Informe de TC de tórax

Hallazgos:
Examen técnicamente adecuado, con buena opacificación de la arteria pulmonar y sus ramas. No se observan defectos de llene en el árbol arterial pulmonar compatibles con trombos. Tronco de la arteria pulmonar de 26 mm de diámetro. Cámaras cardiacas de tamaño conservado, con relación VD/VI < 1. Grandes vasos mediastínicos de calibre normales. Placas de ateromas calcificadas en el arco aórtico y arteria subclavia izquierda. Derrame pleural derecho masivo con atelectasia casi completa del pulmón ipsilateral. Engrosamiento pleural derecho, más destacado la región basal con algunas imágenes nodulares asociadas hacía anterior. Derrame pleural izquierdo leve, sin evidencia de engrosamiento pleural. Desplazamiento del mediastino a izquierda. No se observan nódulos sospechosos. No se observan linfonodos mediastínicos aumentados de tamaño. Pericardio sin alteraciones. Árbol traqueo-bronquial principal permeable. Esqueleto torácico sin lesiones infiltrativas.

Impresión:
Examen sin evidencias de tromboembolismo pulmonar. Derrame pleural masivo a derecha, sospechoso de enfermedad neoplásica. Atelectasia pasiva, casi completa del pulmón derecho Leve derrame pleural izquierdo. Ateromatosis aórtica.